TOMOGRAFÍA COMPUTADA DE TÓRAX
DESCRIPCIÓN DE HALLAZGOS: Vía aérea central permeable. Leve engrosamiento de las paredes bronquiales. Focos parcheados en vidrio esmerilado de predominio periférico, que comprometen todos los lóbulos pulmonares. Se asocia a focos de condensación que comprometen gran parte de lóbulos inferiores y en menor medida, aspecto posterior de lóbulos superiores. Atelectasia parcial del LM. Leve engrosamiento septal liso en ambos ápices. Dos nódulos sólidos de 5 y 4 mm adyacente a la cisura menor y en segmento posterior del LSD respectivamente (imagen 149) en parénquima evaluable. Leve derrame pleural bilateral leve. Adenopatía paratraqueal inferior de 11 mm. Linfonodo prominente de 6 mm epipericárdico derecho. Dilatación de la AI. Calcificaciones coronarias. Grandes vasos mediastínicos de trayecto y calibre normal. Calcificaciones parietales aórticas y supraaórticas. Catéter venoso yugular derecho con extremo distal en vena cava superior. Sonda enteral con extremo distal en cuerpo gástrico. Mastectomía izquierda con colección aérea en fosa axilar y con extensión a pared torácica izquierda (47 x 21 x 115 mm), con dos tubos de drenaje en su espesor. Cambios edematosos de las partes blandas y engrosamiento del plano dérmico adyacentes. Signos de daño hepático crónico asociado a moderada ascitis. Nódulo ovalado en espesor de celular subcutáneo anterior a apófisis xifoides de 16 x 12 mm. No se observa lesiones óseas de aspecto agresivo. Fractura por aplastamiento del cuerpo vertebral T8.
IMPRESIÓN: Hallazgos pulmonares altamente sugerentes de neumonía por COVID-19. Adenopatía paratraqueal inferior, posiblemente reactiva. Congestión intersticial asociada a derrame pleural bilateral leve. Dilatación auricular izquierda. Degeneración esclerótica valvular aórtica. Colección aérea axilar y en pared torácica izquierda, en contexto postquirúrgico. Pequeños nódulos pulmonares derechos, de naturaleza indeterminada. Ateromatosis aortocoronaria y supraaórtica. Daño hepático crónico asociado a moderada ascitis. Fractura por aplastamiento del cuerpo vertebral T8. Nódulo hipodérmico pre-xifoideo, indeterminado.